TC de tórax

Hallazgos:
Vía aérea principal permeable. No se observa focos de condensación ni nódulos pulmonares sospechosos. Leve enfisema pulmonar paraseptal. No se identifica derrame pleural. Grandes vasos mediastínicos de calibre normal. Algunas calcificaciones parietales aórticas, principalmente en el arco y aorta descendente. No se observa compromiso cálcico significativo de la aorta ascendente tubular, ésta última presenta algunas placas hipodensas. Corazón de tamaño normal. Calcificaciones coronarias. No se observa derrame pericárdico. No se observa adenopatías. Esqueleto torácico sin lesiones infiltrativas.

Impresión diagnóstica:
Ateromatosis aortocoronaria. Mínimo enfisema pulmonar.